Tomografía computada de tórax

Antecedentes:
Etapificación cáncer duodenal.

Hallazgos:
Vía aérea central principal permeable. No identifico focos de condensación. Pequeñas opacidades mal definidas en segmento superior del lóbulo inferior derecho. Tres nódulos de entre 2 y 3 mm en el lóbulo superior derecho (imágenes 94, 98 y 163). No identifico otros nódulos mayores de 3 mm. Leve enfisema centrolobulillar y paraseptal de predominio en lóbulos superiores. Atelectasia parcial del lóbulo medio. Leve derrame pleural bilateral y pericárdico. Atelectasias en el aspecto posterior de ambos campos pulmonares en relación al derrame. Corazón de tamaño normal. Calcificaciones en vasos coronarios. Aorta torácica de calibre normal, con moderadas placas ateromatosas hipodensas en el arco y aorta descendente, parcialmente calcificadas. Los troncos supraaórticos también muestran leve ateromatosis en sus orígenes. Linfonodos del mediastino y axilares menores de 10 mm. Linfonodo epipericárdico derecho de 5 mm. Esqueleto torácico sin lesiones agresivas evidentes. Secuelas de fracturas consolidadas del segundo, cuarto, quinto, sexto y séptimo arcos costales derechos. Imagen esclerótica en 3º arco costal derecho, con aspecto de foco de enostosis. Nódulo tiroideo derecho de 12 mm.

Impresión diagnóstica:
Nódulos pulmonares derechos de naturaleza indeterminada. Pequeñas opacidades en lóbulo inferior izquierdo, de posible origen inflamatorio. Leve derrame pleural bilateral y pericárdico. Ateromatosis aórtica, coronaria y de vasos supraaórticos. Nódulo tiroideo derecho. Secuelas de fracturas de arcos costales derechos.